Informe de TC de tórax

Hallazgos:
Árbol tráqueo-bronquial principal permeable. La aorta ascendente mide 27 mm y la descendente 22 mm. El tronco de la arteria pulmonar principal mide 24 mm Enfisema centrolobulillar de predominio en los lóbulos superiores. Nódulo de 6 mm y otro de 3 mm. en el segmento anterior del LSD Opacidades nodulares bilaterales menores de 5 mm. Superficies pleurales normales. Linfonodos mediastínicos sin alteración. Corazón de tamaño normal.

Impresión:
Enfisema pulmonar. Nódulos pulmonares de naturaleza indeterminada. ADD: Por tratarse de nódulos pulmonares subcentimétricos no se utiliza medio de contraste, pues no aporta datos significativos para el estudio.